Hallazgos: Leve engrosamiento de paredes bronquiales centrales, mayor en el LII. Atelectasia cicatricial en el segmento lingular inferior. Bronquiectasias en el segmento apicoposterior del LSI. No se observan imágenes de condensación. Áreas de atrapamiento aéreo en cortes espirativos en el LII y segmento lingular. Pequeño nódulo sólido de 3 mm en segmento basal posterior del LII. Grandes vasos mediastínicos de calibre normal. Aorta y arterias coronarias con calcificaciones parietales. Leve ectasia de aorta descendente. No se observa derrame pleural. No se observa linfonodos mediastínicos aumentados de tamaño. Corazón de tamaño normal. Escoliosis dorsal de convexidad derecha. Cambios degenerativos de columna dorsal. Lóbulo tiroideo derecho aumentado de tamaño. Podría existir un nódulo a este nivel.
Impresión: Bronquiectasias en el lóbulo superior izquierdo. Atelectasia cicatricial en segmento lingular inferior. Signos de bronquiolitis constrictiva a izquierda. Ateromatosis aórtica y ectasia de aorta descendente.